Tomografía computada de tórax

Descripción de hallazgos:
Árbol tráqueo-bronquial principal permeable. Grandes vasos mediastínicos de trayecto y calibre normal. Pulmones bien insuflados. Se observan 2 nódulos pulmonares, uno solido en el segmento apicoposterior del LSI, que mide 8 mm, de aspecto indeterminado, y otro calcificado en el segmento basal posterior del LID, que mide 4 mm, de aspecto benigno. No se observa derrame pleural. No se observa linfonodos mediastínicos aumentados de tamaño. Corazón de tamaño normal. Calcificaciones parietales aórticas y coronarias. Bocio multinodular, el mayor de los nódulos mide 2,1 cm el lóbulo tiroideo izquierdo.

Impresión:
Dos nódulos pulmonares, uno en el segmento apicoposterior, de aspecto indeterminado, y otro en el segmento basal posterior del LID, de aspecto benigno. Calcificaciones parietales aórticas y pulmonares. Bocio multinodular.